TC de tórax

Hallazgos:
Árbol tráqueo-bronquial principal permeable. Grandes vasos mediastínicos de trayecto y calibre normal. Como variante anatómica la arteria vertebral derecha nace desde aorta descendente proximal. Pulmones bien insuflados, sin imágenes de condensación. Leve derrame pleural bilateral con densidades lineales de aspecto atelectásico en el parénquima adyacente. No se observa linfonodos mediastínicos aumentados de tamaño. Corazón de tamaño normal.

Impresión:
Leve derrame pleural bilateral con atelectasias laminares adyacentes.